Informe de TC de tórax

Hallazgos:
Árbol traqueo-bronquial principal permeable. Pulmones bien insuflados. No se identifican focos de condensación ni nódulos. Bandas atelectásicas subsegmentarias bibasales, lingulares y del segmento medial de lóbulo medio, ya presentes en estudio previo y de similares características. La línea fino retículo subpleural bilateral. Leve enfisema paraseptal. Superficie pleural y pericardio sin alteraciones. Corazón de tamaño normal. Grandes vasos mediastínicos de calibre normales. Arteria subclavia derecha aberrante, como variante anatómica. Ateromatosis parcialmente calcificada del arco aórtico. No se observan linfonodos mediastínicos aumentados de tamaño. Esqueleto torácico sin lesiones. Reservorio de quimioterapia subclavio izquierdo con extremo distal en vena cava superior.

Impresión:
Estudio sin evidencia de metástasis de primario conocido. Signos de enfermedad pulmonar intersticial leve. Mínimo enfisema pulmonar.